Tomografía computada de tórax

Descripción de hallazgos:
Adecuada opacificación de la arteria pulmonar y sus ramas. Arteria pulmonar y sus ramas lobares y segmentarias permeables, sin defectos de llene endoluminales sugerentes de trombos. Tronco de la arteria pulmonar mide 24 mm. Leve cardiomegalia, por crecimiento de las aurículas. Relación ventrículo derecho - ventrículo izquierdo menor a 1. Tráquea y bronquios principales permeables. Pulmones sin focos de condensación, con extensas áreas de fibrosis, con bronquiectasias y bronquiolectasias por tracción, sin cambios significativos en relación a estudio previo del 15 de octubre. No se observa derrame pleural ni pericárdico. Restantes vasos mediastínicos de calibre y trayecto normales. Reservorio en hemitórax derecho con catéter yugular interno derecho con extremo distal en vena cava superior. Adenopatías mediastínicas e hiliares de hasta 11 mm, sin cambios significativos. Esqueleto sin lesiones destructivas.

Impresión diagnóstica:
Examen sin hallazgos sugerentes de tromboembolismo pulmonar. Enfermedad pulmonar intersticial difusa y adenopatías mediastínicas e hiliares sin cambios significativos.